TC de tórax

Hallazgos:
Árbol traqueo-bronquial principal permeable. Nódulo calcificado de 7 mm en el segmento apicoposterior del LSI. Nódulo de 6 mm adosado a la cisura menor derecha (imagen 132), con características de linfonodo intrapulmonar. Como variante anatómica se identifica cisura accesoria en el lóbulo superior izquierdo. Corazón de tamaño normal. Grandes vasos mediastínicos de trayecto y calibre normales. Pequeñas placas de ateroma calcificado en arco aórtico y aorta descendente. Linfonodos calcificados hiliar y paratraqueal izquierdos. Esqueleto torácico sin lesiones.

Impresión:
Sin imágenes sugerentes de primario pulmonar. Ateromatosis de la aorta.